Informe de TC de tórax
Hallazgos: Árbol tráqueo-bronquial principal permeable. Grandes vasos mediastínicos de trayecto y calibre normal. Finas bandas atelectásicas en los lobulos inferiores y lobulo medio. Nodulo calcificado de 6 mm en el lobulo inferior izquierdo, de aspecto benigno. No se observa derrame pleural. No se observa linfonodos mediastínicos aumentados de tamaño. Corazón de tamaño normal.
Impresión: Examen sin hallazgos patológicos significativos.